Informe de TC de tórax
Hallazgos: Árbol tráqueo-bronquial principal permeable. Grandes vasos mediastínicos de trayecto y calibre normal. Opacidades en vidrio esmerilado y foco de condensación en lóbulo inferior derecho y lóbulo medio. Engrosamiento del intersticio axial en el lóbulo superior derecho, asociado a pequeños focos de condensación peribroncovasculares. No se observa derrame pleural. Adenopatías yugulares, pretraqueales e infracarinales de hasta 13 mm. Remanente tímico en mediastino anterior. Corazón de tamaño normal.
Impresión: Foco de condensación en localizaciones descritas asociadas a compromiso del intersticio axial. Adenopatías mediastínicas.